Tomografía computada de tórax
Hallazgos: Adecuado contraste de la arteria pulmonar y sus ramas, no se observaron trombos. Tronco de la arteria pulmonar de calibre normal. Corazón de tamaño normal, no se observa derrame pericárdico. Extensas calcificaciones coronarias. Aorta permeable y de calibre normal, con placas de ateroma parietales, así como en troncos supraaórticos. No se observaron adenopatías ni derrame pleural. Calcificaciones pleurales basales posteriores bilaterales, mayores a izquierda. Tráquea permeable, secreciones oclusivas en bronquio fuente izquierdo, con extensión a bronquio lobar inferior izquierdo y bronquios segmentarios. También se observan secreciones en los bronquios segmentarios del lóbulo inferior derecho. Enfisema pulmonar paraseptal sustancial, con bula apical derecha de 14 mm. Focos de condensación y atelectasia mal definidos en el lóbulo inferior izquierdo, con mayor compromiso del segmento basal posterior, que no estaban presentes en cortes de tórax de tomografía de abdomen de ingreso. No se identifica nódulos de carácter sospechoso. Atelectasia en banda en el lóbulo inferior derecho. Lóbulo accesorio en el lóbulo inferior derecho hipovascularizado. Sin lesiones óseas de aspecto agresivo. Cálculos calcificados en el lumen vesicular.
Impresión: Sin evidencias de tromboembolismo pulmonar. Focos de condensación - atelectasia del lóbulo inferior izquierdo, compatibles con neumonía, con obstrucción bronquial por secreciones. Ateromatosis aortocoronaria. Enfisema pulmonar. Calcificaciones pleurales bilaterales, inespecíficas. Colelitiasis.